Hallazgos: Traqueocele posterior con tabiques en su interior. Resto árbol traqueo bronquial sin alteraciones. Pulmones adecuadamente insuflados, sin imágenes de condensación ni nódulos. Superficies pleurales y pericardio sin alteraciones. Corazón de tamaño normal. Grandes vasos mediastínicos de trayecto y calibre normal. Linfonodos paraaórticos anteriores e inferiores de 6 y 6,5 mm respectivamente. Hernia hiatal. Esqueleto torácico sin alteraciones tomográficas ni infiltrativas evidentes. Pequeña hernia de Bochdalek izquierda con contenido adiposo.
Impresión: Examen sin hallazgos sugerentes de diseminación de su enfermedad en el tórax. Hernia hiatal.